TOMOGRAFÍA COMPUTADA DE TÓRAX

HALLAZGOS:
Árbol traqueo-bronquial principal permeable. No se observa imágenes de condensación ni nódulos mayores de 5 mm. Superficies pleurales y pericardio sin alteraciones. Corazón de tamaño normal. Grandes vasos mediastínicos de trayecto y calibre normales. Placas parcialmente calcificadas aórticas. No se observa linfonodos mediastínicos mayores de 10 mm. Disminución de altura anterior del cuerpo vertebral T11.

IMPRESIÓN:
Examen sin evidencias de diseminación torácica. Ateromatosis aórtica. Leve acuñamiento de T11.